Informe de TC de tórax

Hallazgos:
Vía aérea principal permeable. Persiste opacidad nodular de morfología poliédrica adyacente a la cisura menor, de aspecto benigno. Nódulo de 4,5 mm en el LID, sin cambios significativos (imagen 106). No se observa aparición de nuevos nódulos. No se observan focos de condensación. Superficies pleurales y pericardio sin alteraciones. Corazón de tamaño normal. Grandes vasos del mediastino de trayecto y calibre conservado. Placas de ateroma calcificadas en aorta descendente y en tronco braquiocefálico. Stent en arteria coronaria descendente anterior. No se observan linfonodos hiliares o mediastínicos aumentados de tamaño. Glándula tiroides de estructura levemente heterogénea. Esqueleto torácico sin evidencia de lesiones traumáticas o infiltrativas. Leve espondilosis dorsal.

Impresión diagnóstica:
Examen sin cambios significativos con respecto a estudio previo.